Informe de TC de tórax

Hallazgos:
Examen limitado por artefacto de movimiento respiratorio. Árbol traqueo-bronquial principal permeable. Moderado a severo enfisema centrolobulillar y paraseptal bilateral, de predominio en lóbulos superiores. Disminución de volumen y focos de condensación en segmentos basales de ambos lóbulos inferiores. Superficies pleurales y pericardio sin alteraciones. Corazón de tamaño normal. Calcificaciones coronarias y en el plano valvular aórtico. Aorta de calibre normal, con placas parietales calcificadas. Tronco de la arteria pulmonar de 31 mm de diámetro, con dilatación de ramas intrapulmonares. Linfonodos mediastínicos de tamaño normal. Esqueleto torácico sin lesiones traumáticas ni infiltrativas evidentes. Nódulos tiroideos. Disminución de la densidad hepática.

Impresión diagnóstica:
Imágenes de condensación y atelectasia en lobulos inferiores, posiblemente en contexto infeccioso. Dilatación de la arteria pulmonar y sus ramas, que puede reflejar hipertensión arterial pulmonar. Enfisema pulmonar. Ateromatosis aortocoronaria y del plano valvular aortico. Nódulos tiroideos. Esteatosis hepática difusa.